TC de tórax

Hallazgos:
Árbol tráqueo-bronquial principal permeable. Grandes vasos mediastínicos de trayecto y calibre normal. Pulmones bien insuflados, pequeña área de consolidación con broncograma aéreo en el segmento apical del lobulo superior derecho, la que rodea el bronquio. Se identifica opacidades cavitadas una de 6 mm y otra de 14 mm en el segmento posterior del lóbulo superior derecho Nódulo de 3 mm en el segmento anterior del lobulo superior derecho. Nódulo cisural de 2.5 en segmento posterior del lóbulo superior derecho. Nódulo de 2 mm en el segmento superior del lóbulo inferior izquierdo. Nódulo de 4 mm paracisural del segmento superior del lobulo inferior derecho. Estos nódulos descritos ya estaban presentes en control previo, salvo el cisural derecho. No se observa derrame pleural. Pleura levemente engrosada a nivel del segmento posterior del lobulo superior derecho No se observa linfonodos mediastínicos aumentados de tamaño. Corazón de tamaño normal. Derrame pericardico laminar. Colelitiasis.

Impresión:
Foco de condensación y dos pequeños nódulos cavitados en lobulo superior derecho, podrían corresponder a infección por hongos. Diminutos nódulos pulmonares, estables. Colelitiasis.